Tomografía computada de tórax
Hallazgos: Árbol traqueo-bronquial principal permeable. Pequeñas imágenes nodulares en la pared lateral izquierda de la tráquea, pudieran corresponder a secreciones. Pulmones sin imágenes de condensación. Nódulo en vidrio esmerilado, de 5 mm en el segmento superior del lóbulo inferior derecho. Nódulos de 4 mm en la periferia del segmento anterior del lóbulo superior derecho y en el segmento lateral del lóbulo medio. Pequeñas opacidades en vidrio esmerilado en la región central del lóbulo medio. No se observa derrame pleural. Corazón de tamaño normal. No se observa derrame pericárdico. Calcificaciones en arterias coronarias. Masa sólida cervical derecha de límites no definidos, que engloba la arteria carótida interna ipsilateral, que se encuentra disminuida de calibre aunque permeable y desplaza la tráquea y la tiroides hacia contralateral. No hay representación de la vena yugular interna ni del tronco venoso braquiocefálico a derecha. Vena cava superior disminuida de calibre, permeable. Restantes vasos del mediastino permeables y de calibre conservado. Linfonodos supraclaviculares izquierdos, mediastínicos paratraqueales derechos superiores e inferiores, subcarinales y paracardiacos izquierdos aumentados de tamaño, dispuestos en conglomerado en la región paratraqueal derecha. Esqueleto torácico sin lesiones destructivas. Foco de enostosis en cuerpo vertebral T3.
Impresión diagnóstica: Masa sólida cervical derecha con compromiso vascular, según lo descrito y masa mediastínica derecha, que impresionan corresponder a conglomerados de adenopatías, asociadas a adenopatías supraclaviculares y mediastínicas. Considerar linfoma como primera posibilidad diagnóstica. Opacidad focal en vidrio esmerilado en el lóbulo medio, posiblemente de naturaleza inflamatoria. Pequeños nódulos pulmonares derechos de naturaleza indeterminada. Ateromatosis coronaria.